Informe de TC de tórax
Antecedentes: Paciente con terapia antirretrovirales. Sospecha de neumonía y derrame pleural.
Hallazgos: Tráquea y bronquios permeables. En la periferia del segmento anterior superior derecho se observa una lesión nodular de 10 mm de diámetro, con numerosos pequeños nódulos centrolobulillares adyacentes. Opacidad nodular de 6 mm en la cisura menor. Leve a moderado derrame pleural derecho con densidad en rango líquido, sin signos de tabicación y sin evidencia de captación de medio de contraste en la superficie pleural. Atelectasia adyacente del lóbulo inferior derecho. En el hemitórax izquierdo se observa un nódulo de 5 mm apical (imagen 61). No se observa derrame pleural izquierdo. Arteria pulmonar de calibre conservado. Aorta torácica de trayecto y calibre normal. Corazón de tamaño normal. Linfonodos hiliares derechos a un levemente aumentados de tamaño. No se observan linfonodos mediastínicos mayores de 10 mm. Estructura ósea sin lesiones destructivas o infiltrativas.
Impresión: Derrame pleural derecho leve a moderado y atelectasia en el lóbulo inferior en relación al derrame. Pequeña imagen nodular del lóbulo superior derecho, que impresiona corresponder a una lesión inflamatoria - infecciosa. Dado el antecedente en el diagnóstico diferencial, entre otras posibilidades, se sugiere considerar una TBC.